TOMOGRAFÍA COMPUTADA DE TÓRAX

HALLAZGOS:
Árbol tráqueo-bronquial principal permeable. Signos de lobectomía inferior derecha. No se observa imágenes de condensación. El nódulo sólido peribroncovascular de 15 mm del lóbulo superior izquierdo no presenta variaciones significativas. También mantienen similar tamaño, dos nódulos sólidos menores de 5 mm ubicados en los segmentos anterior y posterior del LSD (imágenes 79 y 155), este último nódulo era sólo parcialmente visible en estudio anterior adyacente al tubo de drenaje pleural y no ha variado en tamaño. Se han hecho evidentes otros dos nódulos sólidos de 2 y 5 mm en el segmento posterior del LSD y en el lóbulo medio (imágenes 106 y 138), ambos en las proximidades de las suturas. Se ha resuelto casi completamente el derrame pleural derecho. No se observa neumotórax ni derrame pericárdico. Corazón de tamaño normal. Grandes vasos mediastínicos de calibre normal. Aorta elongada con escasa ateromatosis. Falta de representación de las venas yugular interna y braquiocefálica izquierdas, sugerente de trombosis crónica. No se observa linfonodos mediastínicos aumentados de tamaño. Se han retirado los tubos de drenaje pleural y el catéter venoso central derecho. Nódulos tiroideos bilaterales de 15 mm, sin cambios. Esqueleto torácico sin lesiones infiltrativas. Secuelas de fracturas costales derechas, con desarrollo de puentes óseos entre el tercer y cuarto arcos. Alambre de cerclaje esternal en el cuerpo.

IMPRESIÓN DIAGNÓSTICA:
Signos de lobectomía inferior derecha. Aparición de pequeños nódulos en el pulmón derecho. Restantes nódulos pulmonares sólidos bilaterales sin cambios. Resolución del derrame pleural derecho. Ateromatosis aórtica. Resto del estudio sin cambios significativos.